TC de tórax
Hallazgos: Árbol tráqueo-bronquial principal permeable. Escasas imágenes de impactación mucosa bronquial. Ya no es visible opacidad del LSI. Se observa patrón en vidrio esmerilado en segmentos basales bilateralmente, asociado a engrosamiento peribronquiolar de lóbulos inferiores, medios y lingula. Condensación peribroncovascular de segmentos medios, lo que no ha cambiado desde estudio previo. Se observa moderado derrame pleural a derecha y leve a izquierda. Grandes vasos mediastínicos de trayecto y calibre normal. Tronco de arteria pulmonar mide 24 mm. Ateromatosis calcica de la aorta. Corazón de tamaño aumentado. Se observa adenopatía de 1x 2 cm subaortica.
Impresión diagnóstica: Opacidades bibasales en vidrio esmerilado, foco de condensación del LM, y adenopatía mediastínica permanecen estables, al igual que el derrame pleural. Ya no es visible opacidad peribronquial del LSI. Cardiomegalia.